Informe de TC de tórax
Hallazgos: Adecuado contraste de la arteria pulmonar y sus ramas. No se observa defectos de llene sugerentes de trombos. Tronco arterial pulmonar de calibre normal. Corazón aumentado de tamaño, por leve dilatación del VI. Leve cantidad de líquido pericárdico. Aorta torácica de calibre normal, permeable. Catéter central yugular derecho con extremo distal en vena cava superior. Derrame pleural laminar derecho y leve a izquierda. No se observa adenopatías. Vía aérea principal permeable. No se observa focos de condensación ni nódulos de carácter sospechoso. Fenómenos atelectásicos bibasales. Barras y tornillos de osteosíntesis en columna dorsal y lumbar. El primer tornillo derecho transpedicular está contactando la cortical externa del tercer arco costal derecho posterior. No se observan lesiones óseas infiltrativas. Algunas burbujas de gas en las partes blandas paravertebrales dorsales, posiblemente en contexto postquirúrgico.
Impresión: Sin evidencias de tromboembolismo pulmonar. Mínimo derrame pleural bilateral.